Hallazgos: Árbol traqueo-bronquial principal permeable. Fenómenos de impactación mucosa periféricos. Nódulo de 8 mm, en segmento lingular inferior (imagen 249), sin cambios. Opacidades nodulares en LID de 5 y 7 mm (imágenes 166 y 172), sin cambios. No se observa otros nódulos sospechosos. Atelectasias de los segmentos superiores de los lóbulos inferiores, que generan retracción de parénquima y bronquiectasias, mayor a izquierda. Enfisema centrolobulillar y paraseptal , con bula de 3 cm en LSI. Pleura sin alteraciones. Corazón de tamaño normal. Pericardio sin alteraciones. Grandes vasos mediastínicos de trayecto y calibre conservado. Ateromatosis con áreas cálcicas en aorta y troncos supraaórticos. No se observa linfonodos aumentados de tamaño. Hernia hiatal por deslizamiento. Reservorio de quimioterapia en plano subcutáneo torácico izquierdo, con extremo distal en vena innominada. Espondilosis dorsal. No se observa lesiones óseas infiltrativas. Pequeños nódulos hipodensos tiroideos.
Impresión: Nódulos pulmonares sin cambios respecto a estudios previos. Enfisema pulmonar. Hernia hiatal. Ateromatosis aórtica y de vasos supraaórticos.